TC de tórax
Antecedentes clínicos: Aneurisma de la aorta ascendente en control. Se dispone de tomografías previas para comparar desde el año 2015.
Descripción de hallazgos: Válvula aórtica tricúspide, con signos de insuficiencia. Dilatación de la aorta ascendente, mayor en la región sinusal, de leve mayor diámetro que en estudios previos. Las medidas aórticas con reconstrucción multiplanar son las siguientes: Anillo valvular aórtico: 26 mm. Seno de Valsalva: 51 mm. Aorta ascendente tubular: 43 mm. Ascendente distal: 40 mm Aorta proximal al tronco braquiocefálico: 36 mm. Cayado: 30 mm. Istmo aórtico: 24 mm. Aorta torácica descendente: 27 mm. Aorta descendente diafragmática: 24 mm. No se han agregado flap de disección ni hematomas aórticos. La aorta tubular ascendente presenta placas de ateroma no calcificada en el aspecto anterior de 2 mm, sin cambios. Pequeña placa de ateroma ulcerada en aorta torácica descendente de 4 mm, sin variación. Ateromatosis parcialmente calcificada en origen de tronco braquiocefálico y en arterias coronarias, no obstructivas. Persiste leve flap de disección mesentérico con el lumen falso y verdadero permeables, sin cambios. Corazón de tamaño normal. Función sistólica ventricular izquierda conservada, con fracción de eyección de 73%. Aurícula izquierda de tamaño normal. No se ha agregado derrame pericárdico. Tráquea y bronquios de calibre normal. No se han agregado áreas de condensación. Linfonodos mediastínicos de tamaño normal Superficies pleurales normales
Impresión diagnóstica: Dilatación anulo aórtica y aorta ascendente de leve mayor diámetro que en estudios previos. Ateromatosis aortocoronaria y de tronco vasculares supraaórticos, sin cambios. Signos de insuficiencia valvular aórtica Flap de disección de arteria mesentérica sin cambios.